Tomografía computada de tórax
Hallazgos: Traquea y bronquios principales permeables. Múltiples nódulos pulmonares sólidos, algunos espiculados, en ambos campos pulmonares distribuidos en forma difusa. El nódulo de mayor tamaño se ubica en la periferia del segmento basal posterior del lóbulo inferior derecho, mide 13 mm. Bandas atelectásicas en ambos lóbulos inferiores. Grandes vasos mediastínicos de calibre y trayecto conservado. El tronco de la arteria pulmonar mide 22 mm, la aorta ascendente mide 29 mm y la aorta descendente mide 20 mm, de diámetro mayor respectivamente. Placa de ateroma calcificada en el cayado aórtico. No se observan linfonodos mediastínicos ni hiliares aumentados de tamaño. Corazón de tamaño normal. Pericardio sin alteraciones significativas. Superficie pleural impresiona sin alteraciones. No se identifica derrame pleural ni neumotórax. Esqueleto óseo torácico sin lesiones traumáticas ni destructivas evidentes.
Impresión: Múltiples nódulos pulmonares bilaterales, compatibles con implantes secundarios del diagnostico de referencia. Discreta ateromatosis cálcica aórtica.